Tomografía computada de tórax

Antecedentes clínicos:
Síndrome constitucional.

Descripción de hallazgos:
Tráquea y bronquios de calibre normal, permeables. Opacidad focal en vidrio esmerilado en el segmento superior del lóbulo inferior izquierdo de aproximadamente 15 mm. Escasas densidades nodulares centrolobulillares periféricas en el segmento apical del lóbulo superior derecho. No se observa derrame pleural. Corazón de tamaño y configuración normales. Arteria pulmonar de calibre normal. Aorta de calibre normal, con placas de ateroma calcificadas en las paredes, así como en los troncos supraaórticos No se identifica adenopatías en mediastino ni axilares. La glándula tiroides aumentada de examen de volumen, con nódulos hipodensos en ambos lóbulos. No se identifica lesiones óseas destructivas. Cambios degenerativos de la columna dorsal.

Impresión diagnóstica:
Opacidad focal en vidrio esmerilado del lóbulo inferior izquierdo, de naturaleza indeterminada. Se sugiere controlar en 6-12 meses. Algunos signos de bronquiolitis en el lóbulo superior derecho. Ateromatosis aórtica y de troncos supraaórticos. Bocio modular.